Tomografía computada de tórax
Descripción de hallazgos: En ambos pulmones se observan numerosos nódulos distribuidos al azar, en algunas zonas confluentes, la mayoría de ellos de contornos algo irregulares o lobulados, algunos con cavitación central. Las de mayor tamaño alcanzan aproximadamente 2 cm. de diámetro. En ambos pulmones se observa también septos engrosados y aumento de grosor del intersticio axial, lo que sugiere compromiso del conectivo linfático. En el núcleo del lóbulo inferior izquierdo se observa una masa de aproximadamente 2,8 cm. de diámetro máximo de diámetro transversal, que amputa el bronquio del segmento superior del lóbulo inferior izquierdo y el bronquio del segmento basal posterior. Los contornos de esta lesión son irregulares. Derrame pleural izquierdo laminar. Lesión mixta (lítica y esclerótica) en la cabeza de la 11° costilla izquierda. Pequeña lesión lítica en el cuerpo de L1. Reservorio de quimioterapia con catéter subclavio izquierdo ubicado en vena cava superior.
Impresión: Nódulos pulmonares bilaterales compatibles con metástasis. Aumento de grosor del intersticio axial y septal compatible con linfangitis carcinomatosa. Masa de aspecto neoplásico en el lóbulo inferior izquierdo. Lesiones esqueléticas sugerentes de implantes secundarios.